Informe de TC de tórax
Descripción de hallazgos: Árbol traqueo-bronquial principal permeable. Pulmones adecuadamente insuflados, a derecha hay una ausencia de representación del lóbulo medio, asociado a leve engrosamiento de la cisura interlobar. No se observan imágenes de condensación ni nódulos sospechosos. Superficies pleurales y pericardio sin alteraciones. Corazón , con aumento de tamaño de las cavidades derechas. No se observan signos de CIA o ventricular. Drenaje venoso anómalo completo del pulmón derecho en la vena cava inferior, con una vena que recorre desde superior a inferior y que se asocia a menor volumen pulmonar. Aorta torácica y tronco de la arteria pulmonar de calibre conservado. Arteria pulmonar derecha de calibre normal. No se observan linfonodos mediastínicos aumentados de tamaño. Esqueleto torácico sin lesiones traumáticas ni infiltrativas evidentes. Pequeño nódulo tiroideo derecho posterior, sin cambios al comparar con tomografía de cuello reciente.
Impresión: Drenaje venoso anómalo del pulmón derecho a la VCI asociado a leve menor desarrollo pulmonar. Signos de sobrecarga de cavidades derechas. Pequeño nódulo tiroideo derecho.